Descripción de hallazgos:
Arbol tráqueo bronquial permeable. No se observa imagen de condensación. Nódulo calcificado de 3 mm de aspecto benigno en el lóbulo superior izquierdo. No se observa derrame pleural. Vasos mediastínicos de calibre normal. Corazón de tamaño normal. Pericardio sin alteraciones. Tres linfonodos paracardíacos derechos, el mayor de 10 mm. de diámetro. Nódulos mamarios con calcificaciones, dos a izquierda y tres a derecha, el mayor de 13 mm.

Impresión:
Adenopatías paracardíacas. Nodulos mamarios calcificados.